Tomografía computada de tórax
Descripción de hallazgos: Árbol tráqueo-bronquial principal permeable. Pulmones moderadamente insuflados, no se visualiza nódulos. Persisten múltiples focos de condensación parchada, periféricos comprometiendo de manera predominante los segmentos basales asociadas a bronquiectasias y bronquiolectasias, sin cambios significativos respecto a examen previo. No se demuestra cavitacion. No se observa derrame pleural. Persisten linfonodos mediastínicos, sin cambios respecto a examen previo en localizaciones aortopulmonar, pretraqueal y perihiliar. Corazón de tamaño normal. Grandes vasos mediastínicos de trayecto y calibre normales.
Impresión diagnóstica: Persistencia de focos de condensación periféricos de predominio basal, que pueden corresponder a neumonia organizada (OP).